Tomografía computada de tórax

Hallazgos:
Árbol traqueo-bronquial principal permeable, con algunas imágenes de impactación mucosa hacia la periferia. No se observa imágenes de condensación. Nódulos sólidos de 4 mm en el segmento anterior del LSD (imagen 61, serie 1) y en el segmento superior del LID (imagen 172). Otra imagen nodular triangular de 7 mm adyacente a la cisura menor, con aspecto de un linfonodo (imagen 160). Superficie pericárdica sin alteraciones. Engrosamiento pleuropulmonar apical bilateral de aspecto cicatricial. Corazón de tamaño normal. Grandes vasos mediastínicos de trayecto y calibre normales. Placas parcialmente calcificadas aortocoronarias y en válvula aórtica. No se observa linfonodos mediastínicos aumentados de tamaño. Esqueleto torácico sin lesiones infiltrativas evidentes. Fracturas por aplastamiento de los cuerpos vertebrales T6, T7, L1, L2 y L3, osteroporóticas. Fractura del aspecto anterior de la tercera y cuarta costilla derecha. Esófago de calibre normal, con leve engrosamiento parietal distal, y hernia hiatal con algunos pliegues gástricos engrosados. Tiroides de tamaño normal, con algunas imágenes nodulares y calcificaciones en su espesor. Colecistectomizada. Dilatación de la vía biliar extrahepática de hasta 10 mm, sin un factor obstructivo identificable.

Impresión:
Leve engrosamiento parietal esofágico distal y hernia hiatal. Nódulos pulmonares derechos, inespecíficos. Ateromatosis aortocoronaria y valvular aórtica. Fracturas por aplastamiento de los cuerpos vertebrales T6, T7, L1, L2 y L3. Fracturas costales derechas. Nódulos tiroideos.